TC de tórax

Descripción de hallazgos:
Se obtiene adecuada opacificación de la arteria pulmonar y de sus ramas principales. No identifico defectos de llene centrales o asociados a dilatación vascular sugerentes de trombos agudos. En la rama de la arteria pulmonar para el segmento anterior del lóbulo superior derecho se observa un defecto de llene lineal de igual ubicación a un trombo ya conocido en estudio de 2015. Corazón de tamaño normal, con adecuada relación las cámaras ventriculares y sin signos de sobrecarga derecha. Tronco de la arteria pulmonar de 31 mm. Aorta torácica de calibre normal, sin alteraciones parietales significativas. Pericardio fino, sin derrame. No se observa derrame pleural. Vía aérea principal permeable. No se observa focos de condensación ni nódulos mayores de 6 mm. Patrón en mosaico bilateral, con áreas de atenuación en vidrio esmerilado de distribución en parche. Persiste sin cambios significativos el leve retículo y las bronquiectasias y bronquiolectasias por tracción, de predominio periférico. No ha aparecido panalización. Nódulos bilaterales calcificados, benignos. Linfonodos mediastínicos de tamaño conservado. Linfonodo hiliar derecho de 10 mm. Esqueleto torácico sin lesiones agresivas evidentes.

Impresión:
Tromboembolismo pulmonar del segmento anterior del LSD de aspecto crónico. Enfermedad pulmonar intersticial difusa, con algunos elementos de fibrosis, estable. Leve dilatación del tronco de la arteria pulmonar.